Hallazgos:
En el territorio vascular pulmonar no se observan defectos de llene que sugieran tromboembolismo. El tronco de la arteria pulmonar principal mide 29 mm. Corazón de tamaño normal, con relación ventrículo derecho - ventrículo izquierdo menor de 1. Aorta torácica de calibre conservado. Linfonodos hiliares y mediastínicos sin alteraciones. Tráquea y bronquios permeables, de calibre conservado. Bandas atelectásicas basales bilaterales mayores en la base del hemitórax izquierdo. No se observa derrame pleural. Nódulo tiroideo izquierdo de 2.6 cm de diámetro.

Impresión:
Sin hallazgos sugerentes de trombo embolismo pulmonar. Bandas atelectásicas bilaterales. Nódulo tiroideo izquierdo como hallazgo incidental.